Hallazgos:
Vía aérea principal permeable. No se observan focos de condensación. Nódulos pulmonares bilaterales en todos los lóbulos de distribución aleatoria, con discreto predominio periférico. Los de mayor tamaño se ubican en los segmentos lateral del lóbulo medio (8 mm, imagen 190) y basal lateral del lóbulo inferior derecho (11 mm, imagen 256), y no eran evidentes en el estudio de 2016. No se identifica derrame pleural ni pericárdico. Corazón de tamaño normal. Grandes vasos mediastínicos permeables, de calibre normal. El tronco de la arteria pulmonar mide 28 mm. Ateromatosis aórtica y de vasos supraaórticos. Menor calibre de la vena yugular interna izquierda, inespecífico, puede ser secundario a oclusión antigua. Adenopatías cervicales inferiores izquierdas de 12 mm, prevascular y paratraqueal inferior izquierda de 10 mm. No se observan lesiones óseas de aspecto agresivo.

Impresión:
Nódulos pulmonares bilaterales, de naturaleza indeterminada. Pueden corresponder a metástasis. Adenopatías cervicales inferiores izquierdas y mediastínicas. Ateromatosis aórtica y de vasos supraaórticos.